Antecedentes:
Nódulos pulmonares. ¿Evolutividad? Obs infección fúngica. Se dispone de exámenes previos, último del 29-06-19.

Hallazgos:
Examen limitado por artefacto movimiento Vía aérea principal permeable. Varios nódulos sólidos bilaterales de bordes mal definidos, periféricos, en su mayoría en las regiones medio-superiores del pulmón, peribroncovasculares, impresionan estables respecto a estudio previo, el mayor de 14 mm (imagen 176) en el lóbulo medio, similar al estudio previo. Micronódulos centrolobulillares en lóbulos inferiores y, en menor cuantía en el lóbulo medio, similares a previos. Atelectasia parcial en ambos lóbulos inferiores. Se han agregado derrame pleural bilateral leve a moderado, de mayor cuantía a derecha. Pericardio fino. Corazón de tamaño normal. Ateromatosis aortocoronaria. Grandes vasos mediastínicos de trayecto habitual. El tronco de la arteria pulmonar mide 33 mm de diámetro. Linfonodo paratraqueal derecho inferior y subcarinal aumentado de tamaño mide hasta 19 mm y 16 mm de diámetro respectivamente, sin cambios. Espondilosis dorsal multisegmentaria. No se observan lesiones óseas traumáticas ni destructivas en esqueleto torácico. Catéter venoso central con extremo en aurícula derecha La porción visible del abdomen destaca linfonodos aumentado de tamaño alrededor del tronco celíaco y esplenomegalia. Pequeño cuerpo extraño metálico en las partes blandas de la pared torácica inferior derecha.

Impresión diagnóstica:
Nódulos sólidos bilaterales y micronódulos centrolubilillares que impresionan similares respecto a estudio previo, posiblemente de origen inflamatorio - infeccioso. Por las características de los nódulos de mayor tamaño, no es posible descartar infección fúngica. Se ha agregado derrame pleural bilateral leve a moderado. Adenopatías mediastínicas. Dilatación de la arteria pulmonar. Ateromatosis aorto-coronaria.